Informe de TC de tórax

Descripción de hallazgos:
Vía aérea principal permeable. Nódulo 3mm (img. 24) en segmento lateral de LM y de 2 mm (img. 116) en segmento basal posterior derecho, calcificados. No se observan imágenes de condensación, ni derrame pleural. Superficies pleurales y pericárdica sin alteraciones. Corazón de tamaño normal. Grandes vasos mediastínicos de calibre y trayectos normales. El tronco de la arteria pulmonar mide 20 mm y la aorta ascendente mide 33 mm. No se observan linfonodos mediastínicos mayores a 10 mm. Esqueleto torácico sin lesiones destructivas. Imagen quistica tiroidea izquierda.

Impresión:
Examen sin hallazgos sugerentes de diseminación en el tórax Nódulo tiroideo izquierdo, posiblemente un quiste.